Tomografía computada de tórax
Hallazgos: Vía aérea principal permeable. No se observa imágenes de condensación. Nódulo de 4 mm en segmento lateral del lóbulo medio, que no ha variado de tamaño respecto a examen previo. No se observa derrame pleural ni neumotórax. Grandes vasos mediastínicos de calibre y trayecto normales. Corazón de tamaño normal. No se observa linfonodos mediastínicos mayores de 10 mm.
Impresión diagnóstica: Nódulo pulmonar derecho sin cambios.